Hallazgos:
En relación a examen previo se evidencia aumento de tamaño de la condensación en el segmento ápico-posterior y anterior del lóbulo superior izquierdo, asociado a vidrio esmerilado en pulmón adyacente de reciente aparición al igual que algunos nódulos centrolobulillares en el mismo lóbulo. Han aparecido condensaciones periféricas en el segmento basal posterior y lateral del lóbulo inferior izquierdo. Derrame pleural de leve cuantía en hemitórax izquierdo de reciente aparición. La adenopatía prevascular descrita en examen previo presenta aumento de su centro necrótico. Resto de examen sin cambios significativos.

Impresión diagnóstica:
Condensación del lóbulo superior e inferior izquierdos con progresión en relación a examen previo, asociado a leve derrame pleural y adenopatías mediastínicas con centro necrótico sugerentes de proceso tuberculoso.